TOMOGRAFÍA COMPUTADA DE TÓRAX

DESCRIPCIÓN DE HALLAZGOS:
Árbol tráqueo-bronquial principal permeable. Grandes vasos mediastínicos de trayecto y calibre normal. Pulmones bien insuflados, sin imágenes de condensación. En segmento apical del lóbulo superior derecho se identifica nódulo subpleural de 7,2 mm y nódulo de 2,5 mm. En segmento medial del lóbulo medio se identifica nódulo de 3,2 mm de diámetro. En segmento anterior del lóbulo superior izquierdo se identifican 2 nódulos de 3,5 mm y 2,8 mm respectivamente. En segmento superior del lóbulo inferior izquierdo se identifica nódulo de 3,4 mm. Bula subpleural de 1,5 cm en la periferia del segmento singular inferior. No se observa derrame pleural. No se observa linfonodos mediastínicos aumentados de tamaño. Corazón de tamaño normal.

IMPRESIÓN:
Nódulos pulmonares de naturaleza indeterminada. Pequeña bula subpleural izquierda.